TC DE TÓRAX
HALLAZGOS: Árbol tráqueo-bronquial principal permeable. Condensaciones basales posteriores bilaterales con disminución de volumen. No se observa derrame pleural. Grandes vasos mediastínicos de trayecto y calibre normal. Pequeño defecto lineal en la arteria pulmonar derecha. No se observa linfonodos mediastínicos aumentados de tamaño. Corazón de tamaño normal. Vía venosa con extremo distal en aurícula derecha. Lesiones escleroticas en esternon y cuerpos vertebrales dorsales.
IMPRESIÓN DIAGNÓSTICA: Atelectasias bibasales. Lesiones oseas blasticas. Pequeño defecto en arteria pulmonar derecha, sugerente de material residual de TEP.